Hallazgos: Examen técnicamente adecuado, con buena opacificación de la arteria pulmonar y sus ramas. Defectos de llene centrales en arteria pulmonar derecha principal, con extensión a arteria lobar superior e interlobar y parcial extensión a arterias segmentarias ipsilaterales anterior del lóbulo superior, medial y lateral del lóbulo medio, y a todos los segmentos basales del lóbulo inferior. A izquierda se observan defectos de llene sugerentes de trombos en las arterias segmentarias anterior del lóbulo superior y a todos los segmentos basales del lóbulo inferior. Tronco de la arteria pulmonar aumentado de calibre, mide 32 mm de diámetro. Cámaras cardiacas de tamaño conservado, con relación VD/VI < 1. Grandes vasos mediastínicos de calibre y trayecto conservados. Ateromatosis cálcica aorto-coronaria y de vasos supraaórticos. No se observan linfonodos mediastínicos aumentados de tamaño. Leve derrame pleural bilateral. Árbol traqueo-bronquial principal permeable. Leves bronquiectasias de los segmentos basales de ambos lóbulos inferiores y anteriores de ambos lóbulos superiores. Atelectasias subsegmentarias del segmento anterior del lóbulo superior derecho, inferior de la língula, anteromedial del lóbulo inferior izquierdo y basales posterior y lateral de forma bilateral. Infiltrados en vidrio esmerilado de ubicación peribroncovascular en segmento apical del lóbulo superior derecho y apico-posterior del lóbulo superior izquierdo, asociado a algunas opacidades en banda asociado a bronquieectasias a derecha.. Fractura por aplastamiento con acuñamiento anterior del cuerpo vertebral de T6. Incidentalmente se observa sobredistensi{on vesicula, mide 110 mm de longitud y leve cantidad de l{iquido libre peritoneal.
Impresión: Tromboembolismo pulmonar bilateral, sin evidencias de sobrecarga ventricular.. Aumento de calibre arteria pulmonar. Opacidades en vidrio esmerilado y en banda en ambos lóbulos superiores, que pueden ser residuales o inflamatorios-infecciosas. Derrame pleural bilateral leve. Ateromatosis aorto-coronaria y de vasos supraaórticos. Atelectasias subsegmentarias bilaterales. Fractura por aplastamiento de cuerpo vertebral de T6. Sobredistensión vesicular, que puede ser por colecistitis aguda o ayuno prolongado. Se sugiere evaluar con ecografía.